Informe de TC de tórax

Hallazgos:
Vía aérea principal permeable. No se observan nódulos pulmonares mayores de 5 mm. Persiste un pequeño nódulo de 3 mm en el segmento basal posterior del lóbulo derecho (194), sin cambios respecto estudio previo. No se observan focos de condensación. Persisten los signos de bronquiolitis constrictiva en el LII. No se observan adenopatías hiliares ni mediastínicas Superficies pleurales y pericardio sin alteraciones. Grandes vasos mediastínicos de trayecto y calibre conservado. Corazón tamaño normal. Pequeño nódulo tiroideo derecho, de menor tamaño. Esófago - entero anastomosis permeable, sin colecciones antecedentes Reservorio en hemitórax anterior derecho, con extremo distal de catéter en vena cava superior. Lesión ósea de aspecto no agresivo del noveno arco costal posterior derecho sin cambios. No se identifican lesiones óseas traumáticas.

Impresión diagnóstica:
Sin evidencias de diseminación de su enfermedad en el tórax.